TC de tórax
Hallazgos: Árbol traqueo-bronquial principal permeable. Tubo traqueal con extremo distal a 32 mm de la carina. El cuff del tubo impresiona sobredistendido. Aumento de la atenuación en vidrio esmerilado de distribución difusa en el lóbulo superior derecho, asociado a pequeños focos de relleno alveolar en los lóbulos superiores, a izquierda de ubicación periférica con cavitación central. Atelectasias subsegmentarias en los lóbulos inferiores. Enfisema centrolobulillar escaso. Nódulo calcificado de 5 mm de la lóbulo superior izquierda, benigno. Leve derrame pleural bilateral. No se observa derrame pericárdico. Corazón de tamaño normal. Calcificaciones en arterias coronarias. Grandes vasos mediastínicos de trayecto y calibre normal. Ateromatosis cálcica en el arco aórtico y aorta descendente. Aumento de volumen y densidad retroesofágico en el tercio medio, a la altura del arco aórtico, mejor caracterizado en estudio contrastado contemporáneo de cuello . No se observa linfonodos mediastínicos mayores de 10 mm. Esqueleto torácico sin lesiones traumáticas ni destructivas.
Impresión: Focos de relleno alveolar y vidrio esmerilado en lóbulos superiores que pueden ser de origen inflamatorio - infeccioso, el foco cavitado a izquierda hace plantear como posibilidad una embolia séptica. Colección retroesofágica, mejor caracterizada en TC de cuello. Leve derrame pleural bilateral. Enfisema pulmonar escaso. Ateromatosis cálcica aorto-coronaria.